Tomografía computada de tórax

Hallazgos:
Tráquea y bronquios permeables. Parénquima pulmonar de estructura conservada, sin focos de condensación. Los pequeños nódulos pulmonares visualizados en estudio anterior no presentan variaciones. Bandas atelectásicas basales posteriores bilaterales, sin variaciones. Grandes vasos y corazón sin cambios. Linfonodos hiliares y mediastínicos normales. Esófago distendido, con líquido en su interior.

Impresión:
Pequeños nódulos pulmonares sin cambios respecto a examen previo.